Tomografía computada de tórax

Hallazgos:
Árbol traqueo-bronquial principal permeable, con engrosamiento difuso de las paredes bronquiales. Persiste el engrosamiento del intersticio axial y periférico compatible con edema de predominio en ambas bases y de menor cuantía respecto a examen previo Focos de atenuación en vidrio esmerilado y reticulo intralobulillar de predominio basal y periférico. No se observan panalización. Pequeñas condensaciones en LM y basal izquierdo, de menor magnitud. Leve derrame pleural bilateral, mayor a derecha, con material de pleurodesis. Hernias diafragmáticas posteriores bilaterales y hernia diafragmática anterior, con contenido de tejido adiposo, sin cambios. Hernia Corazón de tamaño normal. Leve derrame pericárdico. Edema del tejido adiposo mediastínico anterior y superior, así como también, del tejido celular subcutáneo de la pared torácica, de similar magnitud respecto a examen previo. Grandes vasos mediastínicos de trayecto y calibre normales. No se observan linfonodos mediastínicos aumentados de tamaño. Esqueleto torácico sin lesiones traumáticas ni infiltrativas evidentes.

Impresión diagnóstica:
Signos de edema intersticial bilateral, mayor en las regiones inferiores, de menor magnitud que en estudio anterior. Extenso edema del mediastino y tejido celular subcutáneo, sin cambios significativos. Leve derrame pleural bilateral y leve derrame pericárdico. Cambios post-pleurodesis. El leve retículo y vidrio esmerilado basal pudiera estar en contexto de una enfermedad intersticial inicial.